TOMOGRAFÍA COMPUTADA DE TÓRAX

HALLAZGOS:
No se observan adenopatías ni masas mediastínicas. Disminución de volumen del LSI. Estenosis de un bronquio subsegmentario apicoposterior del LSI, con imagen de broncocele hacia distal. Opacidades parcheadas bilaterales con patrón de atenuación en mosaico , con predominio en LSI, caracterizado por áreas hiperlúcidas densas de menor vascularización y signos de patología de la vía aérea (paredes bronquiales engrosadas, dilatación cilíndrica y atrapamiento aéreo). Vasos mediastínicos de calibre y trayecto normal. Como variante anatómica, la arteria carótida izquierda se origina a nivel del tronco braquicefálico. Placas de ateroma en la aorta descendente. Pequeños nódulos pulmonares calcificados a izquierda. Corazón de tamaño normal.

IMPRESIÓN:
Sin evidencias de masa mediastínica. Broncocele en el LSI y signos de patología de la vía aérea (bronquiolitis constrictiva).